Descripción de hallazgos:
Árbol traqueo-bronquial principal permeable. Leve engrosamiento de las paredes bronquiales. No se observan imágenes de condensación. Nódulos centrolobulillares con morfología de árbol en brote de distribución difusa, mayor en lóbulos superiores. Trazas de enfisema paraseptal bilateral. No se identifica derrame pleural ni pericárdico. Corazón de tamaño normal. Grandes vasos mediastínicos de trayecto y calibre normales. Ateromatosis calcificada de aorta y vasos supraaórticos. No se observan linfonodos mediastínicos aumentados de tamaño. Aparición de fracturas por aplastamiento de T5 y T7, no presentes en examen previo. El resto de las fracturas desde T9 a T12 no presentan variaciones significativas. Fracturas costales bilaterales, sin cambios. Cambios degenerativos de columna lumbar. Incidentalmente se observa el hígado aumentado de tamaño y disminuido en su densidad.

Impresión diagnóstica:
Enfermedad de la vía aérea central y periférica, posiblemente en contexto inflamatorio - Infeccioso. Enfisema paraseptal leve, sin variaciones significativas. Ateromatosis aórtica supraaórticos. Fracturas vertebrales múltiples, con aparición de fracturas en T5 y T7, no visibles previamente. Hepatomegalia. Esteatosis hepática